TC de tórax

Hallazgos:
Tráquea y bronquios principales permeables. Pequeño traqueocele derecho de 5 mm. No se observan focos de condensación ni nódulos pulmonares. Superficies pleurales normales. Grandes vasos de configuración y calibre conservado. Corazón de tamaño normal. No se observan linfonodos hiliares o mediastínicos aumentados de tamaño. Glándulas supra renales normales. Quistes hepáticos.

Impresión:
Examen sin hallazgos significativos.